Tomografía computada de tórax

Hallazgos:
Tráquea y bronquios principales permeables. No se observan imágenes de condensación ni nódulos pulmonares sospechosos. Finas bandas atelectásicas bibasales. No se observa derrame pleural. Pericardio sin alteraciones. Mínimo engrosamiento pleuroparenquimatoso en ambos lóbulos superiores. Corazón de tamaño normal. Tronco arteria pulmonar mide hasta 31 mm, con relación arteria pulmonar / aorta menor de 1. Resto de los grandes vasos mediastínicos de calibre y trayecto conservados. Placas ateromatosas hipodensas aórticas y de vasos supraaórticos, parcialmente calcificadas. No se identifican linfonodos mediastínicos ni hiliares aumentados de tamaño. Pequeño linfonodo paracardíaco derecho de 7 mm. No se observan lesiones óseas infiltrativas ni destructivas evidentes.

Impresión:
Ateromatosis aórtica y de vasos supraaórticos. Pequeño linfonodo paracardíaco derecho, indeterminado.